INFORME DE TC DE TÓRAX

ANTECEDENTES:
Cáncer avanzado de primario desconocido, deterioro ventilatorio y compromiso de conciencia. Se compara con tomografía del 11 de noviembre de 2017.

DESCRIPCIÓN DE HALLAZGOS:
Examen limitado, por acentuado artefacto de movimiento respiratorio. Vía aérea principal permeable. Divertículo traqueal posterolateral derecho de 26 mm, sin cambios. Ha aparecido un foco de condensación que compromete los segmentos basales del lóbulo inferior derecho. Nódulos pulmonares bilaterales de distribución aleatoria, de distintos tamaños, que han crecido respecto examen previo, a modo de ejemplo, un nódulo del segmento apical del lóbulo superior derecho de 14 mm (imagen 112) medía 11 mm y otro nódulo de 14 mm del segmento apicoposterior de lóbulo superior izquierdo (imagen 112) media 9 mm. También han aparecido nódulos, p.ej., un nódulo del segmento apical del lóbulo superior derecho de 14 mm (imagen 120). Leve retículo subpleural bilateral asociado a algunas bronquiolectasias por tracción. No se observa derrame pleural. Nódulos pleurales izquierdos, el de mayor tamaño en el segmento basal posterior del lóbulo inferior, de 25 mm, estable. Grandes vasos mediastínicos de calibre conservado. Calcificaciones parietales aórticas. Corazón de tamaño conservado. Calcificaciones coronarias y en el plano valvular aórtico. No se observa derrame pericárdico. Adenopatías cervicales inferiores, mediastínicas paratraqueales inferiores derechas, subcarinales, paracardíacas derechas e hiliares derechas, la mayor de 28 mm en el hilio derecho, mayor que en examen previo (23 mm). Esqueleto torácico sin lesiones infiltrativas. Acentuados cambios degenerativos en la columna vertebral, especialmente en la unión cérvico - dorsal, con anterolistesis de C5 sobre C6. Imagen metálica en la región retroareolar izquierda.

IMPRESIÓN DIAGNÓSTICA:
Foco de condensación del lóbulo inferior derecho. Nódulos pulmonares bilaterales de mayor número y tamaño. Signos de enfermedad pulmonar difusa, con algunos elementos de fibrosis. Adenopatías cervicales inferiores, mediastínicas e hiliares derechas, de leve mayor tamaño. Ateromatosis aortocoronaria. Nódulos pleurales izquierdos, estables.